Informe de TC de tórax

Hallazgos:
Árbol traqueo-bronquial principal permeable. No se observan focos de condensación. En el pulmón derecho han aparecido dos nódulos semisólidos de aspecto inflamatorio en el LSD de 2 y 3 mm (imagen 76). Los nódulos pulmonares del LSD descritos en estudios previos miden actualmente 4 mm (imagen 68) y 5 mm (imagen 126), sin cambios significativos respecto a estudio previo. En el pulmón izquierdo en el segmento ápico-posterior del LS persisten los nódulos anteriormente descritos, de 7 mm (imagen 33), 7 y 8 mm (imagen 39), sin variaciónes significativas. Nódulo semisólido en la língula de aspecto inflamatorio, mide 3 mm (imagen 206). Opacidades reticulares asociadas a bronquiectasias por tracción del lóbulo inferior derecho y, en menor grado, del lóbulo inferior izquierdo, no presentan cambios. Superficies pleurales y pericardio sin alteraciones. Corazón de tamaño normal. Leve dilatación de la aorta ascendente hasta 40 mm, sin cambios . Resto de los vasos mediastínicos de trayecto y calibre normal. No se observan signos de tromboembolismo pulmonar de este control. No se observa linfonodos mediastínicos ni hiliares aumentados de tamaño. Cambios degenerativos de la columna lumbar.

Impresión diagnóstica:
Nódulos pulmonares de naturaleza indeterminada sin cambios significativos. Pequeños nódulos del LSD y Língul, posiblemente inflamatorios. Leve dilatación de aorta ascendente.